DESCRIPCIÓN DE HALLAZGOS:
Traquea y bronquios fuentes permeables. Persiste imagen nodular endoluminal en el bronquio para el segmento posterior del lóbulo superior derecho, sin cambios. Incontables nódulos y masas pulmonares bilaterales de similar tamaño que en examen previo. La masa del segmento apical del lóbulo superior derecho ha disminuido de tamaño, mide 31 mm (en el anterior media 42 mm). Imágenes de condensación adyacentes en el segmento anterior del lóbulo superior derecho aunque de menor tamaño. Engrosamiento septal nodular bilateral sin variaciones. Derrame pleural laminar derecho y leve a izquierda, de menor cuantía que en examen previo. Contenido hiperdenso en el espacio pleural izquierdo, compatible con material de pleurodesis. Grandes vasos mediastínicos de calibre y trayecto normales. Corazón levemente aumentado de tamaño, con crecimiento del ventrículo derecho. Persiste linfonodo paratraqueal inferior derecho, de 7 mm, sin cambios. Imágenes líticas y escleróticas vertebrales y costales, sin variaciones. Cemento en cuerpos vertebrales dorsales inferiores y lumbares superiores.

IMPRESIÓN:
Control de Ca de pulmón, con disminución de tamaño del tumor primario. Lesiones secundarias estables en tamaño. Derrame pleural laminar derecho y leve izquierdo, de menor cuantía que en examen previo. Cambios post pleurodesis izquierdos. Engrosamiento septal nodular bilateral, que puede estar dado por linfangitis carcinomatosa. Cardiomegalia leve con crecimiento de ventrículo derecho. Lesiones óseas metastásicas sin variaciones.